Hallazgos: Examen técnicamente adecuado, con buena opacificación de la arteria pulmonar y sus ramas. Defecto de llene endoluminal compatibles con trombos de ramas subsegmentarias a nivel lingular y basal derecho. Tronco de la arteria pulmonar de 29 mm de diámetro. Cámaras cardiacas de tamaño conservado, con relación VD/VI < 1. Derrame pericárdico laminar. Grandes vasos mediastínicos sin alteraciones. Adenopatías mediastínicas en mayor tamaño, a nivel prevascular que miden hasta 26 mm. Resto de compromiso mediastínico e hiliar sin variación significativa. Árbol traqueo-bronquial principal permeable. Focos de relleno alveolar y patrón de árbol en brote hacia segmento posterior del lóbulo superior derecho. Moderado derrame pleural bilateral, mayor a izquierda, no visible en estudio previo. Atelectasias pasivas bibasales. Esqueleto torácico sin lesiones traumáticas ni infiltrativas evidentes. Sonda enteral avanzada hacia el estómago.
Impresión: Signos de tromboembolismo pulmonar bilateral en ramas subsegmentarias, sin signos de sobrecarga a derecha. Focos de relleno alveolar y patrón de árbol en brote de aspecto inflamatorio- infeccioso. Derrame pericárdico laminar. Moderado derrame pleural bilateral, no visible en estudio previo. Atelectasias pasivas bibasales. Leve aumento de tamaño de adenopatías mediastínicas. Resto de examen sin variación significativa.